Informe de TC de tórax

Hallazgos:
Examen técnicamente adecuado, con buena opacificación de la arteria pulmonar y sus ramas. Se observan defectos de llene compatibles con trombos a nivel de ramas segmentarias del LSD. Tronco de la arteria pulmonar de 24 mm de diámetro. Relación VD/VI < 1. Ambos valores en rango normal. Grandes vasos mediastínicos de trayecto y calibre normales. Ateromatosis cálcica del arco aórtico. Linfonodo paracardiaco de 6 mm. Corazón de tamaño normal. No se observa derrame pericárdico. Extenso derrame pleural bilateral, mayor a izquierda. Árbol traqueo-bronquial principal permeable. Atelectasia de lóbulos inferiores. Atelectasias subsegmentarias en LSI Esqueleto torácico sin alteraciones significativas

Impresión diagnóstica:
Tromboembolismo pulmonar segmentario del LSD, sin signos de sobrecarga ventricular derecha. Moderado-severo derrame pleural bilateral, asociado a atelectasia de lóbulos inferiores.